Informe de TC de tórax

Hallazgos:
Arbol traqueo-bronquial principal permeable. No se observan imágenes de condensación. Nódulo pulmonar en segmento medial del lóbulo medio, mide 6 mm, de menor tamaño que en examen previo (imagen 118). Nódulo subpleural de 4 mm en segmento anterior del lóbulo superior derecho, sin cambios respecto a estudio previo (imagen 81). Otros dos nódulos no mayores de 3 mm tampoco presentan cambios (Img 75 y 62 a derecha e izq respectivamente). Superficies pleurales y pericardio sin alteraciones. Corazón de tamaño normal. Grandes vasos mediastínicos son de calibre y trayecto conservado. Catéter con reservorio en pared torácica derecha, con extremo distal en vena cava superior. No se observan linfonodos mediastínicos aumentados de tamaño. Aumento de tamaño difuso de la glándula tiroides. No se observan lesiones óseas destructivas en esqueleto torácico.

Impresión:
Nódulo pulmonar en segmento medial del lóbulo medio, de menor tamaño que en examen previo. Los otros nódulos visibles sin variaciones. Bocio difuso.